Descripción de hallazgos: Arbol traqueo-bronquial principal permeable. No se observan imágenes de condensación. Nódulos pulmonares sólidos bilaterales, que comparativamente con estudio previo no han variado significativamente de tamaño (ejemplos: nódulos de 4 mm en segmentos apical y anterior del lóbulo superior derecho (imagen 72 y 94 respectivamente), en el segmento lateral del lóbulo medio (imagen 155) y en el segmento basal lateral del LID. Nódulo poligonal de 6 mm en el segmento basal posterior, sugerente de linfonodo). En el segmento anteromedial del lóbulo inferior izquierdo persiste estable el nódulo de mayor tamaño, que mide 6 mm (imagen 184). No han aparecido nuevos nódulos. Superficies pleurales y pericardio sin alteraciones. Corazón de tamaño normal. Calcificaciones en vasos coronarios. Grandes vasos mediastínicos de calibre y trayecto conservado. Ateromatosis cálcica en el arco aórtico y aorta descendente. No se observan adenopatías mediastínicas. Hernia hiatal por deslizamiento, con ascenso del fondo gástrico al tórax, asociada a dilatación esofágica. Cambios degenerativos en columna dorsolumbar. Elementos de fijación en columna lumbar. Pequeños nódulos mamarios derechos, sin cambios.
Impresión: Nódulos pulmonares bilaterales estables respecto a estudio de 2016 y dado su temporalidad probablemente benignos. Ateromatosis aórtica y coronaria. Hernia hiatal.